TC de tórax
Antecedentes clínicos: Shock séptico. Estafilococcemia
Hallazgos: Tubo traqueal bien situado. Moderado derrame pleural bilateral y atelectasia en los lóbulos inferiores en relación al derrame. Bandas atelectásicas subsegmentarias en el pulmón derecho. No se observan opacidades de relleno alveolar. Vías venosas en vena cava superior. Arteria pulmonar de calibre conservado. Aorta torácica de trayecto y calibre normal. Corazón de tamaño normal. Adenopatía paratraqueal superior derecha de 16 mm, heterogénea, aspecto inflamatorio. Sonda enteral avanzada abdomen. Esófago de grosor conservado. En relación a la articulación esternoclavicular izquierda, extendiéndose hacía la pared anterior , el músculo esternocleidomastoideo y la región superior del mediastino, se observa un aumento de volumen de las partes blandas difuso, multiloculado, de 6,5 cm aproximadamente, con realce de periférico, y aumento de densidad tejido adiposo adyacente, que posiblemente corresponde a un proceso inflamatorio a este nivel. La cortical ósea de la clavícula discretamente irregular y con gas en su espesor. Cambios degenerativos de columna. Edema de la región mamaria izquierda.
Impresión: Aumento de volumen de partes blandas en relación a la articulación esternoclavicular izquierda, compatible con proceso inflamatorio - Infeccioso Adenopatía paratraqueal superior derecha. Derrame pleural bilateral y atelectasia pasiva en los lóbulos inferiores.